Hallazgos: Adecuado contraste de la arteria pulmonar y sus ramas, no se identifica defectos de llenado sugerentes de trombos. El tronco de la arteria pulmonar es de calibre normal. Corazón de tamaño conservado. Ha aparecido derrame pleural bilateral moderado con densidad líquida y sin signos de loculación. Atelectasia parcial de los lóbulos inferiores. Persisten áreas de relleno alveolar y vidrio esmerilado parcheadas de predominio basal, han aumentado los focos de relleno alveolar peribroncovasculares del lóbulo superior derecho, del lóbulo medio y del lóbulo superior izquierdo, así como el engrosamiento septal bilateral. Estructuras del mediastino sin cambios. Mínimo derrame pericárdico. Se instalado una segunda prótesis esofágica desde la unión de los tercios medio y distal del esófago hasta el cardias. Abundante contenido de retención endoluminal. Resto del examen sin variaciones significativas.